INFORME DE TC DE TÓRAX

HALLAZGOS:
Árbol traqueo-bronquial principal permeable. Leve dilatación bronquial en las bases pulmonares. Pulmones sin imágenes de condensación. Nódulo sólido de 5 mm en segmento anterior del lóbulo superior izquierdo (Imagen 61). Quiste de 10 mm de paredes finas en lóbulo medio. Tenue patrón de atenuación en mosaico pulmonar bilateral, con opacidades parcheadas en vidrio esmerilado, inespecífico. No se observa derrame pleural. Dilatación apical del VI, con adelgazamiento de la pared septal, probablemente secuelar isquémico. Pericardio sin alteraciones. Dilatación del tronco arteria pulmonar, mide 34 mm. Restantes vasos mediastínicos de trayecto y calibre normales. Ateromatosis aórtica. Leve dilatación de arterias bronquiales desde la aorta descendente proximal. No se observa adenopatías mediastínicas. Algunos linfonodos calcificados hiliares derechos. Hernia hiatal por deslizamiento, sin signos de complicación actual. Esqueleto torácico sin lesiones traumáticas ni destructivas. Marcapasos en región pectoral anterior izquierda, con electrodos en orejuela derecha y tercio apical del VD.

IMPRESIÓN:
Pequeño nódulo pulmonar del lóbulo superior izquierda, de naturaleza indeterminada. Pequeñas bronquiectasias cilíndricas bibasales. Dilatación de la arteria pulmonar. Ateromatosis aórtica. Leve dilatación de arterias bronquiales. Hernia hiatal.